TC DE TÓRAX

DESCRIPCIÓN DE HALLAZGOS:
Aorta torácica de calibre normal con calcificación de sus paredes al igual que las arterias coronarias. Corazón de tamaño conservado. Mínimo derrame pleural derecho y leve derrame pericárdico. Foco de consolidación periferico en segmento lateral del lóbulo medio, de aproximadamente 40 mm. Condensación atelectásica de los segmentos basales del lóbulo inferior derecho. No observo adenopatías mediastínicas. Imágenes de abdomen inferior, muestran esteatosis hepática y quiste renal izquierdo, además de una imagen de nódulo supra renal izquierdo.

IMPRESIÓN:
Foco de consolidación del lóbulo medio, que se sugiere controlar hasta completa resolución. Derrame pleural derecho. Esteatosis hepática difusa. Ateromatosis aorto coronaria. Nódulo supra renal izquierdo.